Informe de TC de tórax

Descripción de hallazgos:
Árbol tráqueo-bronquial principal permeable. Grandes vasos mediastínicos de trayecto y calibre normal. CVC subclavio izquierdo con extremo distal en vena cava superior. Pulmones bien insuflados, pequeños focos de atenuación en vidrio esmerilado en LSD. Se observan dos pequeños nódulos en segmentos lateral del lóbulo medio (mide 6 mm) y segmento apicoposterior del LSI (mide 4 mm), de aspecto indeterminado. Condensación atelectásica del LII. Extenso derrame pleural izquierdo No se observa linfonodos mediastínicos aumentados de tamaño. Se visualizan linfonodos axilares bilaterales que miden hasta 8 mm. Corazón de tamaño normal. Neumomediastino.

Impresión:
Condensación atelectásica del lóbulo inferior izquierdo asociado a derrame pleural severo ipsilateral. Pequeños focos de atenuación en vidrio esmerilado del pulmón derecho pueden corresponder a áreas de condensación inicial. Nódulos pulmonares de aspecto indeterminado. Neumomediastino